Tomografía computada de tórax
Hallazgos: Árbol traqueo-bronquial principal permeable. No se observa imágenes de condensación ni nódulos mayores de 5 mm. Superficies pleurales y pericardio sin alteraciones. Corazón de tamaño normal. Se ha retirado catéter de quimioterapia derecho; ha aparecido un trombo central en vena yugular interna derecha. Resto de vasos mediastínicos de trayecto y calibre normales. No se observa linfonodos mediastínicos aumentados de tamaño. Esqueleto torácico sin lesiones traumáticas ni infiltrativas evidentes. Imagen esclerotica en 5° arco costal posterior izquierdo compatible con foco de enostosis. Pequeña hernia diafragmática posterior derecha con contenido adiposo. Nódulo en el plano muscular subescapular derecho de 20 mm con densidad de tejido adiposo, posiblemente lipoma.
Impresión diagnóstica: Control de cáncer de colon, sin evidencia de diseminación intratorácica. TVP yugular derecha de aspecto agudo.